INFORME DE TC DE TÓRAX

HALLAZGOS:
Aorta de calibre normal. Corazón de tamaño conservado. No observo adenopatías mediastínicas hiliares ni supraclaviculares. Vía aérea central de calibre conservao. Pulmones de volumen y arquitectura normal, sin áreas de consolidación o nódulos.

IMPRESIÓN:
Examen sin evidencias de diseminación de primario conocido.